Tomografía computada de tórax

Descripción de hallazgos:
Árbol traqueo-bronquial principal permeable. Pulmones adecuadamente insuflados, sin imágenes de condensación. Se aprecia dos nódulos pulmonares sólidos de 4 y 2 mm en los segmentos apical y anterior de LSD respectivamente. Banda cicatricial y bronquiectasias aisladas en el segmento superior del lóbulo inferior derecho. Superficies pleurales y pericardio sin alteraciones. Corazón de tamaño normal. Escasa ateromatosis cálcica aortocoronaria. No se observa linfonodos mediastínicos aumentados de tamaño. Algunas calcificaciones inespecíficas paratraqueales e hiliares derechas, sin significado patológico actual. Bocio difuso con extensión intra torácica que se proyecta lateral y posterior la tráquea y se relaciona con la imagen descrita en la radiografía. Esqueleto torácico sin lesiones.

Impresión diagnóstica:
Nódulo pulmonares sólidos inespecíficos. Ateromatosis cálcica aortocoronaria. Bocio difuso.